Descripción de hallazgos:
Árbol tráqueo-bronquial principal permeable. La masa espiculada descrita a nivel del segmento anterior del lóbulo superior derecho que compromete al bronquio segmentario y tiene estrecho contacto con la pleura mediastínica mide 32 mm (40 mm en estudio previo). Los nódulos espiculados descritos en segmento apicoposterior del lóbulo superior izquierdo han disminuido marcadamente de tamaño, miden 7 y 8 mm (antes 26 y 28 mm). Opacidades mal definidas de distribución en parche y algunos nódulos en vidrio esmerilado en ambos campos pulmonares. No se observa derrame pleural ni neumotórax. No se observa linfonodos mediastínicos aumentados de tamaño. Grandes vasos mediastínicos de trayecto y calibre normal. Corazón de tamaño normal.

Impresión:
Disminución de tamaño de las masas pulmonares, mayor a nivel del lóbulo superior izquierdo.